TC de tórax
Hallazgos: Tráquea y bronquios permeables. No se observan signos sugerentes de daño de la vía aérea. Signos enfermedad pulmonar intersticial caracterizado por opacidades lineales irregulares de predominio periférico y vidrio esmerilado en esta misma zonas. Algunas bronquiolectasias por tracción en el lóbulo inferior derecho. Estas alteraciones predominan en las bases pulmonares. No se observan signos sugerentes de atrapamiento aéreo Condensación en el segmento basal lateral y posterior del lóbulo inferior derecho. Quiste del espacio aéreo aislado en el lóbulo inferior izquierdo. No se observa derrame pleural o neumotórax. Aorta torácica y arteria pulmonar de calibre conservado. Corazón de tamaño normal. Linfonodos mediastínicos e hiliares aumentados de tamaño, de hasta 13 mm. Linfonodos cervicales inferiores y axilares normales. Estructura ósea sin lesiones destructivas o infiltrativas.
Impresión: Signos de enfermedad pulmonar intersticial con elementos de fibrosis. Adenopatías mediastínicas, con mayor probabilidad en el contexto de su enfermedad intersticial. Condensación basal posterior derecha.